Tomografía computada de tórax

Hallazgos:
Árbol traqueo-bronquial principal permeable. Escasas imágenes de enfisema paraseptal y quistes enfisematosos. No se observan imágenes de condensación. Atelectasia subsegmentaria basal izquierda. No se observan nódulos sospechosos. Leves cambios fibrosos basales caracterizados por opacidades lineales periféricas, dilatación bronquial e imágenes quísticas que se confunden con el enfisema. Superficies pleurales y pericardio sin alteraciones. Corazón de tamaño normal. Grandes vasos mediastínicos de trayecto normales. Tronco de la arteria pulmonar de 30mm de diámetro. Aorta y coronarias con calcificaciones parietales. Aumento del tejido adiposo en el mediastino. No se observan linfonodos mediastínicos aumentados de tamaño. Cambios degenerativos en cuerpos vertebrales dorsales.

Impresión:
Leve enfisema. Discretos cambios fibrosos basales. Ateromatosis aórtica.